HALLAZGOS: Se obtuvo buena representación del tronco y las ramas de la arteria pulmonar. No se observan defectos de llenado sugerentes de trombos. Calibre del tronco de la arteria pulmonar alcanza 2,4 cm. La relación entre el diámetro del ventrículo derecho y el ventrículo izquierdo es menor a 1. Traquea y bronquios principales permeables. Campos pulmonares bien expandidos. No hay condensaciones. No hay signos de enfermedad de vía aérea pequeña. No se observa derrame pleural. Corazón de tamaño normal. No hay derrame pericardico.
IMPRESIÓN: Examen sin alteraciones evidentes.